TOMOGRAFÍA COMPUTADA DE TÓRAX
HALLAZGOS: Árbol traqueo-bronquial principal permeable. Variante de la segmentación bronquial, con ausencia de lóbulo medio y un pequeño bronquio para el segmento apical del lóbulo superior derecho, que emerge directamente desde el bronquio fuente derecho. Pulmones sin imágenes de condensación ni nódulos sospechosos. Superficies pleurales y pericardio sin alteraciones. Corazón de tamaño normal. Grandes vasos mediastínicos de trayecto y calibre normales. Placas de ateroma hipodensas parietales aórticas. No se observa adenopatías. Acuñamiento de cuerpo vertebral de T6 y leve espondilosis dorsal, resto del esqueleto torácico sin lesiones. Catéter venoso central con reservorio en zona pectoral derecha y extremo en vena cava superior.
IMPRESIÓN DIAGNÓSTICA: Examen sin evidencia de diseminación secundaria. Acuñamiento vertebral dorsal medio. Ateromatosis aórtica.